Informe de TC de tórax
Hallazgos: Examen con opacificación subóptima de las ramas principales de la arteria pulmonar. En estas condiciones, no se observan defectos de llenado en la circulación arterial pulmonar que sugieran trombos. Tronco de la arteria pulmonar de calibre normal, mide 29 mm. Corazón aumentado de tamaño, con dilatación de cavidades derechas. Leve derrame pericárdico. Aorta de calibre normal, permeable. Dilatación de las venas cavas. Drenaje venoso pulmonar anómalo del LSI hacia la vena braquiocefálica izquierda. Cánula de retorno de ECMO, con extremo distal en vena cava superior. Cánula de drenaje de ECMO, con extremo distal en vena cava inferior. Catéter venoso central subclavio izquierdo con extremo distal en vena braquiocefálica izquierda. Tubo traqueal a 41 mm de la carina. Secreciones traqueales bajas abundantes, que se extienden a los bronquios principales, con oclusión prácticamente completa del bronquio izquierdo y de los bronquios lobares de este lado. Condensación - atelectasia que compromete más del 75% del volumen pulmonar, con predominio de la atelectasia en los lóbulos inferiores y de la condensación en los lóbulos superiores, especialmente a derecha. Vidrio esmerilado difuso en los ápices pulmonares. Leve enfisema pulmonar paraseptal y centrolobulillar. Derrame pleural bilateral de moderada cuantía, sin signos de loculación. Leve derrame pericárdico. No se observa linfonodos aumentados de tamaño. Esqueleto torácico sin lesiones de aspecto agresivo. Sonda enteral con extremo distal infradiafragmático.
Impresión diagnóstica: Sin evidencias de tromboembolismo pulmonar. Condensación - atelectasia extensa bilateral. Signos de obstrucción bronquial por secreciones a izquierda. Dilatación de cámaras cardíacas derechas y de venas cavas. Drenaje venoso pulmonar anómalo parcial izquierdo a vena innominada. Derrame pleural bilateral moderado y derrame pericárdico leve.